Tomografía computada de tórax

Hallazgos:
Vía aérea principal permeable, actualmente con menos secreciones. Se ha retirado tubo traqueal. Derrame pleural moderado a derecha y leve a izquierda, con atelectasias secundarias lobar inferior derecha y segmentarias del LII. No ha aparecido focos de condensación ni nódulos sospechosos. Nódulo sólido de 3 mm en segmento lateral del lóbulo medio, sin cambios respecto a estudio previo. No se identifica neumotórax. Se ha retirado la vía venosa central de inserción periférica y se han instalado una vía venosa central yugular derecha que presenta leve enfisema partes blandas en su trayecto subcutáneo y muscula y un catéter venoso yugular izquierdo, ambos con extremo distal en unión cavo-atrial. Se ha resuelto la colección hemática de la pared del esófago. Se ha retirado la endoprótesis esofágica. Se mantiene sonda de alimentación con trayecto transgástrico. Persiste material de hemostasia en el tercio distal de la pared esofágica a derecha. También persisten los cambios inflamatorios del tejido adiposo adyacente a la pared esofágica en su tercio distal- Corazón tamaño normal, leve derrame pericárdico, algo mayor en estudio previo. Grandes vasos mediastínicos de trayecto y calibre normales. No se observan adenopatías mediastínicas. No han aparecido lesiones óseas traumáticas ni destructivas en el esqueleto torácico. Edema de pared torácica derecha.

Impresión diagnóstica:
No han aparecido focos de condensación. Derrame pleural bilateral, moderado a derecha y leve izquierda con atelectasia lobar inferior derecha y segmentarias del LII. Resolución del hematoma del tercio distal del esófago a derecha, persistiendo leves cambios inflamatorios del tejido adiposo adyacente. Leve aumento del derrame pericárdico. Leve enfisema de partes blandas en el sitio de inserción de la vía venosa yugular derecha.